TC de tórax

Hallazgos:
Árbol traqueo-bronquial principal permeable. Pulmones adecuadamente insuflados, sin imágenes de condensación ni nódulos mayores a 3mm. Difuso enfisema centrolobulillar. Atelectasias subsegmentarias bibasales. Moderado derrame pleural bilateral. Superficie del pericardio sin alteraciones. Corazón de tamaño normal. Grandes vasos mediastínicos de trayecto normal. Aneurisma de la aorta tóraco-abdominal descrita en estudio de abdomen. Calcificaciones parietales en el arco aórtico. Mínimo defecto de llene parietal de rama subsegmentaria de la arteria para el segmento posterior del lóbulo superior derecho, podría corresponder a un pequeño trombo, con atelectasia subsegmentaria en el territorio irrigado. No se observan linfonodos mediastínicos aumentados de tamaño. Fracturas costales antiguas del cuarto, quinto y séptimo arco costal anterior derecho. No se observan otras lesiones traumáticas ni infiltrativas.

Impresión:
Dudoso defecto de llene que podría corresponder a tromboembolismo pulmonar subsegmentario del segmento posterior del lóbulo superior derecho. Enfisema centrolobulillar. Moderado derrame pleural bilateral. Aneurisma de la aorta tóraco-abdominal.